Informe de TC de tórax

Hallazgos:
Examen técnicamente adecuado, con buena opacificación de la arteria pulmonar y sus ramas. No se observan defectos de llene en el árbol arterial pulmonar compatibles con trombos. Tronco de la arteria pulmonar de 38 mm de diámetro. Resto de los grandes vasos mediastínicos de trayecto y calibre normales. Ateromatosis de la aorta y vasos supraaórticos y arterias coronarias. Corazón aumentado de tamaño a expensas del ventriculo izquierdo, sin signos de sobrecarga ventricular derecha. Calcificaciones del plano valvular aórtico. No identifico derrame pericárdico. No se observan adenopatía mediastínicas. Adenopatías hiliares calcificadas derechas. Vía aérea central permeable. Engrosamiento parietal bronquial difuso. Múltiples pequeños focos de condensación en el lóbulo medio, língula y segmento basales de ambos pulmones. Engrosamiento septal liso difuso mayor en segmentos basales a derecha. Derrame pleural bilateral de leve cuantía, sin signos de loculación.

Impresión:
Examen sin evidencia de tromboembolismo pulmonar. Signos de congestión pulmonar caracterizado por engrosamiento del intersticio axial y periférico y derrame pleural bilateral de leve cuantía. Focos de condensación múltiples que podrían estar en contexto de congestión o ser de origen inflamatorio - Infeccioso. Cardiomegalia a expensas del ventrículo izquierdo. Dilatación del tronco de la arteria pulmonar, sugerente de hipertensión pulmonar. Ateromatosis aórtica, de vasos supraaórticos y arteria coronaria. Adenopatías hiliares calcificadas a derecha.